TC de tórax
Descripción de hallazgos: Árbol traqueo-bronquial principal permeable. No se observo imágenes de condensación ni nódulos sospechosos. Nódulo subsolido de 4 mm en língula superior. (imagen 148) Nódulo triangular menor de 3 mm compatible con linfoadenopatía cisural. Superficies pleurales y pericardio sin alteraciones. Corazón de tamaño normal. Relación VD/VI <1. Grandes vasos mediastínicos de trayecto y calibre normales. No se observan linfonodos mediastínicos aumentados de tamaño. Esqueleto torácico sin lesiones traumáticas ni infiltrativas evidentes. Fractura con signos de consolidación del quinto arco costal anterior derecho. Escaso paso de contenido adiposo abdominal por defectos posteriores diafragmáticos (hernia de Bochladek) bilateral mayor a derecha.
Impresión: Pequeños nódulos pulmonares de aspecto benigno. Fractura costal no reciente. Examen sin otros hallazgos de significado patológico.